HALLAZGOS:
Árbol tráqueo-bronquial principal permeable. Grandes vasos mediastínicos de trayecto y calibre normal. Pulmones bien insuflados, sin imágenes de condensación. Tres nódulos sólidos de 3 mm en el segmento basal lateral del lóbulo inferior izquierdo (imagen 106, 116 y 127). Nódulo de 4 mm en segmento basal posterior del LID (imagen 138). Nódulo de 3 mm en segmento anterior del lóbulo superior izquierdo (imagen 75) . No se observa derrame pleural. No se observa linfonodos mediastínicos aumentados de tamaño. Corazón de tamaño normal.

IMPRESIÓN:
Pequeños nódulos pulmonares. de naturaleza indeterminada.